Informe de TC de tórax

Hallazgos:
Aorta torácica de calibre y trayecto conservados en todos sus segmentos. No se observa engrosamientos parietales, hematoma intramural ni flap de disección. Medidas de la aorta: Segmento Medida (mm) Anillo valvular aórtico 33 Porción sinusal 35 Unión sino-tubular 30 Aorta ascendente proximal 28 Aorta ascendente distal 29 Arco aórtico transverso 26 Arco aórtico distal 25 Istmo 22 Aorta descendente 20 Aorta infradiafragmática 18 Aorta a la altura del tronco celíaco 18 Aorta a la altura de la arteria mesentérica superior 18 Aorta a la altura de las arterias renales 16 Aorta infrarrenal 15 Orígenes de los troncos supraaórticos, tronco celíaco, arteria mesentérica superior y arterias renales permeables. Como variante anatómica, la arteria vertebral izquierda nace del arco aórtico. Tronco de la arteria pulmonar de 25 mm de diámetro. Corazón de tamaño normal. Linfonodos mediastínicos de tamaño normal. Superficies pleurales y pericardio sin alteraciones. Árbol traqueo-bronquial principal permeable. Pulmones sin imágenes de condensación ni nódulos sospechosos. Atelectasias subsegmentarias bibasales. Esqueleto torácico sin lesiones.

Impresión:
Examen sin hallazgos de significado patológico.